INFORME DE TC DE TÓRAX
HALLAZGOS: Árbol traqueobronquial principal permeable. Tenue engrosamiento bronquial. No se observa imágenes de condensación. Moderado enfisema pulmonar septal sustancial y centrolobulillar leve, la bula de mayor tamaño a izquierda mide 93 mm, de similar cuantía. Los tres nódulos conocidos que se controlan, del segmento basal anterior del lóbulo inferior derecho que miden 7 mm (imagen 219), nódulo lingular de 5 mm (imagen 191) y el nódulo subpleural de 3 mm en el segmento basal lateral del lóbulo inferior izquierdo (imagen 273), no muestran variaciones. No han aparecido otros nódulos. No se observa derrame pleural. Superficie pleural lisa. Grandes vasos mediastínicos de calibre y trayecto conservado. Corazón de tamaño normal, sin derrame. No se identifica adenopatías. Masa de partes blandas de baja densidad con calcificaciones gruesas en la pared anterolateral izquierda del esófago medio, de 51 por 20 mm en el plano axial, con leve dilatación proximal, asociado a contenido líquido, sin variaciones significativas. No han aparecido lesiones óseas agresivas. Hernia hiatal por deslizamiento.
IMPRESIÓN: Pequeños nódulos pulmonares bilaterales indeterminados, sin cambios significativos. Moderado enfisema pulmonar buloso, estable. Masa del esófago medio, sin variaciones. Resto del estudio sin nuevos hallazgos de relevancia que consignar.